Informe de TC de tórax
Descripción de hallazgos: Árbol tráqueo-bronquial principal permeable. Grandes vasos mediastínicos de trayecto y calibre normal. Tenues opacidades en vidrio esmerilado de predominio central en lóbulos superiores de aspecto inflamatorio residual. Bandas atelectásicas en língula y lóbulos inferiores Derrame pleural izquierdo marginal. No se observa linfonodos mediastínicos aumentados de tamaño. Corazón de tamaño normal.
Impresión diagnóstica: Escasas opacidades de aspecto residual inflamatorio. Derrame pleural marginal izquierdo.